Informe de TC de tórax

Hallazgos:
Examen limitado por artefacto de movimiento respiratorio y adquisición en espiración. Ascenso diafragmático derecho. Vía aérea principal permeable. Traqueostomía bien situada, a 48 mm de la carina. Foco de condensación y atelectasia del lóbulo inferior derecho. Atelectasia de gran parte del lóbulo inferior izquierdo. Pequeños focos de relleno alveolar periféricos nodulares en los lóbulos superiores. Leve derrame pleural bilateral, algo mayor a izquierda. No se observa neumotórax. Grandes vasos mediastínicos permeables y de calibre conservado. Calcificaciones parietales aórticas. Algunas varices adyacentes al esófago distal. Corazón aumentado de tamaño, a expensas del VI, que mide 54 mm de diámetro. Calcificaciones coronarias. No se observa derrame pericárdico. Linfonodos mediastínicos de hasta 10 mm en el eje menor. Linfonodos hiliares derechos de hasta 12 mm. Linfonodos cervicales inferiores izquierdos de hasta 14 mm. Catéteres centrales bilaterales con extremos distales en vena cava superior. Sonda enteral avanzada a abdomen. Esqueleto torácico sin lesiones destructivas.

Impresión:
Foco de condensación y atelectasia del lóbulo inferior derecho. Pequeños focos de relleno alveolar en lóbulos superiores, que pueden ser de origen inflamatorio. Leve derrame pleural bilateral y atelectasia del lóbulo inferior izquierdo. Dilatación ventricular izquierda. Ateromatosis aortocoronaria. Linfonodos mediastínicos, cervicales inferiores izquierdos e hiliares derechos levemente aumentados de tamaño..